Tomografía computada de tórax
Descripción de hallazgos: Examen técnicamente adecuado, con buena opacificación de la arteria pulmonar y sus ramas. No se observan defectos de llene en el árbol arterial pulmonar compatibles con trombos. Tronco de la arteria pulmonar de 31mm de diámetro. Cámaras cardiacas de tamaño conservado, con relación VD/VI < 1. Placas ateromatosas aórticas. No se observan linfonodos mediastínicos aumentados de tamaño. Superficies pleurales y pericardio sin alteraciones. Árbol traqueo-bronquial principal permeable. Pulmones moderadamente insuflados, sin imágenes de condensación ni nódulos, con algunas bandas atelectásicas bibasales. Esqueleto torácico sin lesiones.
Impresión diagnóstica: Examen sin evidencias de tromboembolismo pulmonar. Tronco de la arteria pulmonar prominente, de estimarse necesario evaluar con ecocardiograma. Ateromatosis aórtica.